TC de tórax

Descripción de hallazgos:
Tráquea y bronquios permeables, de calibre conservado. Distribuidas principalmente en las regiones medias y superiores de ambos campos pulmonares, se observan opacidades lineales intralobulillares y subpleurales, asociado a aumento de densidad en vidrio esmerilado tenue, que impresionan corresponder a la evolución de las opacidades pulmonares de octubre del 2013. No se observan focos de condensación ni nódulos sospechosos. Enfisema pulmonar de predominio centrolobulillar. No se observa derrame pleural. Grandes vasos mediastínicos y corazón sin cambios. Arterosclerosis aórtica, de troncos supraaórticos y arterias coronarias. Linfonodos hiliares y mediastínicos de tamaño normal. No se observan lesiones óseas destructivas.

Impresión:
Examen sin hallazgos sugerentes de diseminación secundaria del tórax. Opacidades lineales y tenue aumento de densidad en vidrio esmerilado asociado, que impresionan corresponder a las imágenes residuales del proceso pulmonar previo. Enfisema pulmonar. Arterio-esclerosis aórtica y coronaria.